INFORME DE TC DE TÓRAX

DESCRIPCIÓN DE HALLAZGOS:
Tráquea y bronquios de calibre normal, permeables. Condensación hipodensa con atelectasia entre los segmentos basal anterior y basal lateral del lóbulo inferior derecho. No se observa evidente de estenosis, ocupación o dilatación bronquial. Banda atelectásica subsegmentaria distal. Nódulo calcificado en segmento apicoposterior de lóbulo superior izquierdo de 11 mm y de 4 mm segmento superior del lóbulo inferior izquierdo. Pequeños nódulos subcisurales izquierdos de 1mm. Foco de vidrio esmerilado en segmento apicoposterior del lóbulo superior izquierdo de 26 mm. No hay evidencias de derrame pleural. Corazón de tamaño y configuración normales. Aorta calibre y trayecto normales. El tronco de la arteria pulmonar de calibre normal. Rodeando la región inferior de la tráquea, lo bronquios principales, extendiéndose hacia la regiones hiliares se observaba con tejido de partes blandas de con densidad intermedia que capta medio de contraste. Rodea las estructuras broncovasculares y disminuye el calibre vascular central, particularmente la arteria para los segmentos basales del lóbulo inferior izquierdo que mide hasta 3 mm. Los retornos venosos pulmonares normales. No se observan linfonodos mediastínicos o hiliares aumentados de tamaño. Linfonodos cervicales inferiores y axilares normales. No se observan lesiones óseas destructivas.

IMPRESIÓN:
Hallazgos tomográficos compatibles con fibrosis mediastínica que determina estenosis arterial principalmente de la arteria para segmentos basales del LII. Granuloma pulmonar superior izquierdo, con mayor probabilidad secundario a una TBC previa. Foco de atelectasia y condensación en el lóbulo inferior derecho. Foco de vidrio esmerilado apical izquierdo inespecífico.